Informe de TC de tórax
Hallazgos: Hipoinsuflacion pulmonar bilateral. Árbol tráqueo-bronquial principal de calibre normal y permeable. Condensación pulmonar bibasal, con áreas de vidrio esmerilado, que pueden estar dadas solo por la hipo insuflación del estudio. No hay derrame pleural ni neumotórax. Aorta toráxica, troncos arteriales supra aorticos de calibre normales. Calcificaciones aorticas parietales. Arteria pulmonar de diámetro aumentado mide hasta 35 mm. Corazón aumentado de tamaño, sin derrame pericardico. Calcificaciones de arterias coronarias y válvula mitral. Adenopatía pre traqueal de 22 mm. En cortes inferiores, se identifica nódulo suprarrenal derecho de 26 mm. con densidad grasa.
Impresión diagnóstica: Condensaciones bibasales, correlacionar con clínica y controlar. Signos de hipertensión pulmonar. Ateromatosis calcica de arterias coronarias y aorta toráxica. Adenoma suprarrenal derecho.